TOMOGRAFÍA COMPUTADA DE TÓRAX

HALLAZGOS:
Moderado derrame pleural izquierdo loculado con dos burbujas de gas en su interior. Engrosamiento pleural difuso. En la región superior del derrame se observa una imagen nodular de 12 mm. No se observan otras imágenes nodulares pleurales. Condensación del lóbulo inferior y atelectasia asociado al derrame. Condensación en la región posterior del lóbulo superior izquierdo. Leve derrame pleural derecho y condensación subpleural basal posterior. No se observan nódulos pulmonares. Tráquea y bronquios permeables. Ateromatosis aórtica y de arterias coronarias. Ventrículo izquierdo prominente. Linfonodos mediastínicos de tamaño normal. Hernia hiatal por deslizamiento con líquido en su interior. Signos de daño hepático crónico. Esplenomegalia. Abundante ascitis.

IMPRESIÓN DIAGNÓSTICA:
Moderado derrame pleural izquierdo loculado. Condensación y atelectasia del lóbulo inferior izquierdo asociado al derrame. Condensación en regiones posteriores del lóbulo superior izquierdo. Leve derrame pleural derecho. Ateroesclerosis aórtica y de arterias coronarias. Pequeña hernia hiatal por deslizamiento. Signos de daño hepático crónico e hipertensión portal.